Informe de TC de tórax
Hallazgos: Árbol traqueo-bronquial principal permeable. Extensas opacidades en vidrio esmerilado bilaterales, de distribución peribroncovascular y periférica, que comprometen todos los lóbulos pulmonares, asociados a focos de condensación, de predominio en regiones basales. Superficies pleurales y pericardio sin alteraciones. Corazón de tamaño normal. Calcificaciones coronarias. Grandes vasos mediastínicos de trayecto y calibre normales. No se identifican adenopatías. No se aprecian lesiones óseas traumáticas ni destructivas.
Impresión: Hallazgos tomográficos altamente sugerentes de neumonía por COVID-19. Calcificaciones coronarias.